Tomografía computada de tórax

Hallazgos:
Tráquea y bronquios permeables. Pulmones sin imágenes de condensación ni nódulos. Imagen lineal irregular en relación al segmento ápico-posterior del lóbulo superior izquierdo, sugerente de proceso cicatricial. Persiste leve neumotórax a izquierda, siendo de menor cuantía en el examen previo. No se identifican bulas. Leve derrame pleural izquierdo, asociado a algunas burbujas aéreas. Tubo de drenaje con extremo distal en tercio superior del hemitórax izquierdo. Grandes vasos mediastínicos de trayecto y calibre normal. No se observan linfonodos mediastínicos aumentados de tamaño. El corazón es de tamaño normal.

Impresión:
Persistencia de neumotórax izquierdo de leve cuantía respecto a examen previo. Tubo de drenaje izquierdo bien situado. Leve derrame pleural izquierdo.